TOMOGRAFÍA COMPUTADA DE TÓRAX

HALLAZGOS:
Árbol tráqueo-bronquial principal permeable. Grandes vasos mediastínicos de trayecto y calibre normal. Los focos de condensación en control, del segmento anterior del lóbulo superior derecho y del segmento lateral del lóbulo medio han aumentado de tamaño. Persiste el halo en vidrio esmerilado y la configuración nodular de ellos No han aparecido otros focos. Las lesiones residuales no presentan cambios. Ha aparecido pequeño derrame pleural laminar a izquierda No se observa linfonodos mediastínicos aumentados de tamaño. Corazón de tamaño normal.

IMPRESIÓN:
Focos de condensación en aumento. Considerar la posibilidad de infección por hongos.